TC DE TÓRAX
HALLAZGOS: Árbol traqueo bronquial principal permeable. Persisten las dos lesiones del LSD descritas en examen previo La lesión sólida del segmento posterior de 16 mm, de bordes espiculados y con broncograma aéreo, genera retracción de la superficie pleural adyacente. El nódulo en vidrio esmerilado adyacente no presenta cambios significativos, mide aproximadamente 13 mm. Dos nódulos sólidos de 3 mm en el segmento posterior de lóbulo superior derecho, de aspecto indeterminado. Corazón de tamaño normal. No se observa derrame pericárdico. Grandes vasos mediastínicos son de trayecto y calibre normales. Calcificaciones parietales del cayado y aorta descendente. No se observan linfonodos mediastínicos aumentados de tamaño. Nódulo tiroideo hipodenso derecho de 17 mm con algunas calcificaciones periféricas. No se observa derrame pleural. Esqueleto torácico sin evidencias de lesiones destructivas.
IMPRESIÓN: Lesiones nodulares sólida y subsólida persistentes en el lóbulo superior derecho, ambas sospechosas de neoplasia. Ateromatosis aórtica. Nódulo tiroideo derecho.